Descripción de hallazgos:
Árbol traqueo-bronquial principal permeable. Resolución prácticamente completa de las atelectasias bilaterales, persistiendo sólo finas bandas basales izquierdas. No han aparecido focos de condensación ni nódulos sospechosos. Resolución del derrame pleural bilateral. Corazón de tamaño normal. Pericardio sin alteraciones. Grandes vasos mediastínicos de trayecto y calibre conservados. Pequeñas placas de ateroma calcificadas en el arco aórtico y otras hipodensas en la aorta descendente. No se observan adenopatías mediastínicas, hiliares ni axilares. En el esqueleto torácico no se observan lesiones óseas destructivas. Cambios degenerativos en la columna dorsal. Nódulos tiroideos bilaterales sin cambios.

Impresión diagnóstica:
Estudio torácico sin evidencia de diseminación del primario conocido. Resolución de las atelectasias y del derrame pleural bilateral. Resto del estudio sin cambios.